Informe de TC de tórax
Descripción de hallazgos: Árbol tráqueo-bronquial principal permeable. Extensa ateromatosis de la aorta torácica en todo su trayecto, con múltiples placas ateromatosas irregulares. En aorta descendente proximal se observa una imagen lineal periferica que puede corresponder a un pequeño flap de disección o resto laminar de trombo. Calcificaciones parietales de vasos supra aórticos y arterias coronarias. Pulmones bien insuflados, sin imágenes de condensación. Tenue opacidad en vidrio esmerilado periférico en los lóbulos inferiores, posiblemente por fenómenos hipoventilatorios. No se observan nódulos mayores de 3 mm. Pequeña lesión cistoidea ovalada, que mide hasta 8 mm, en el segmento apicoposterior. No se observa derrame pleural. Numerosos linfonodos mediastínicos, todos menores de 10 mm en el eje menor, paratraqueales, aortopulmonares, paraesofágicos que miden hasta 6 mm de diámetro menor. Corazón de tamaño normal. Espondilosis dorsal.
Impresión: Extensa ateromatosis de la aorta torácica en todo su trayecto, con múltiples placas ateromatosas irregulares.